Tomografía computada de tórax
Hallazgos: Árbol traqueo-bronquial principal permeable. No se observan imágenes de condensación nódulo de 3 mm en el lóbulo superior izquierdo (imagen 149). Superficies pleurales y pericardio sin alteraciones. Corazón de tamaño normal. Grandes vasos mediastínicos de trayecto y calibre normales. No se observan linfonodos mediastínicos aumentados de tamaño. Calcificaciones en linfonodos paratraqueal derecho. Esqueleto torácico sin lesiones infiltrativas evidentes. Disminución de altura de la plataforma superior de L1 Pequeña hernia hiatal.
Impresión: Pequeño nódulo superior izquierdo inespecífico.